Informe de TC de tórax
Descripción de hallazgos: Adecuado contraste de la arteria pulmonar y sus ramas principales, no se observa defectos de llene sugerentes de trombos. El tronco de la arteria pulmonar está dilatado, mide 32 mm. Corazón de tamaño conservado. No se observa derrame pericárdico. Aorta torácica de calibre normal, permeable, con calcificaciones parietales, así como en el origen de los troncos supraaórticos. Catéter yugular derecho con extremo distal en vena cava superior. Pequeña hernia hiatal por deslizamiento. No se observa adenopatías mediastínicas o hiliares. Elevación del hemidiafragma derecho. Vía aérea principal permeable. Nódulos en el segmento apical del lóbulo superior derecho de 27 mm y en el segmento anterior de lóbulo superior izquierdo de 18 mm, periféricos, sólidos. Nódulos sólidos de 8 mm en los segmentos basal anteromedial del lóbulo inferior izquierdo (imagen 156) y en el del segmento anterior del lóbulo superior derecho (imagen 105), este último cavitado. Otro nódulo sólido de 4 mm en el segmento anterior del lóbulo superior izquierdo (imagen 75). Esqueleto torácico sin lesiones destructivas. No se observa derrame pleural.
Impresión diagnóstica: Sin evidencias de tromboembolismo pulmonar. Dilatación del tronco de la arteria pulmonar. Nódulos pulmonares bilaterales, que pueden ser de origen inflamatorio o neoplásico. Ateromatosis aórtica. Hernia hiatal.